Informe de TC de tórax

Hallazgos:
Vía aérea principal permeable. No se observa focos de condensación ni nódulos pulmonares sospechosos. No se identifica derrame pleural. Grandes vasos mediastínicos de calibre conservado. Corazón de tamaño normal, no se observa derrame pericárdico. Linfonodos mediastínicos de tamaño normal. No se observa lesiones óseas destructivas. Disminución difusa de la densidad hepática, compatible con esteatosis. Nódulo hipodenso renal derecho de aspecto quístico, de 25 mm.

Impresión:
Sin hallazgos de significado patológico en el tórax.